Tomografía computada de tórax

Hallazgos:
Volúmenes pulmonares conservados, sin identificarse áreas de opacidades en vidrio esmerilado, masas intraparenquimatosas ni focos de condensación. Escaso componente de enfisema centro acinar en ambos hemitórax. Discretas imágenes de aspecto cicatriciales en ambos vértices pulmonares. Nódulo de 4 mm en segmento lateral del lóbulo inferior izquierdo. Tráquea y bronquios fuentes de trayecto y calibre conservado, permeables. No se identifican adenopatías mediastínicas, hiliares ni axilares. Pequeños linfonodos calcificados hiliares izquierdos. Corazón y grandes vasos de aspecto tomográfico conservado. No hay derrame pleural ni pericárdico.

Impresión diagnóstica:
Pequeño nódulo indeterminado en el LII.